Tomografía computada de tórax
Descripción de hallazgos: Enfermedad pulmonar difusa caracterizada por opacidades en vidrio esmerilado de distribución preferentemente periférica y mayor en las bases, asociada a la presencia de pequeñas formaciones quísticas en su espesor. Enfisema para septal y centro lobulillar. El árbol traqueo bronquial se observa permeable. Las estructuras vasculares mediastínicas no presentan alteraciones salvo algunas placas ateromatosas calcificadas en las paredes aórticas. El mediastino medio se observa algunos linfonodos discretamente aumentados de tamaño. Cámaras cardiacas de tamaño normal. No se observa derrame pleural. No se observa derrame pericárdico.
Impresión diagnóstica: En el contexto de paciente tabaquico los hallazgos descritos son compatibles con neumonía descamativa. Enfisema pulmonar. Ateromatosis cálcica aórtica.